Tomografía computada de tórax

Hallazgos:
Árbol tráqueo-bronquial principal permeable. No se observa focos de condensación ni nódulos mayores de 4 mm. Pequeño nódulo de 3 mm en el segmento basal anterior del lóbulo inferior derecho (imagen 90) sin cambios. Superficies pleurales y pericardio sin alteraciones. Corazón de tamaño normal. Grandes vasos mediastínicos de trayecto y calibre normales. No se observan adenopatías hiliares o mediastínicas. Linfonodo retrocrural derecho de 7 mm, sin cambios. No se identifican lesiones óseas traumáticas ni infitrativas.

Impresión:
Examen sin variaciones significativas.